INFORME DE TC DE TÓRAX

ANTECEDENTES:
CA pulmonar etapa IV en tratamiento.

HALLAZGOS:
Nódulo pulmonar izquierdo de 14 mm sin cambios al comparar con estudio anterior. También persiste el patrón intersticial y micronodular descritos previamente. No se han agregado focos de condensación u otros nódulos. Superficies pleurales normales. Corazón y grandes vasos sin cambios. Linfonodos mediastínicos sin variaciones de tamaño. Persiste el compromiso óseo descrito en estudios anteriores, sin cambios significativos. Fractura costal izquierda consolidada. Hernia hiatal.

IMPRESIÓN:
Estabilidad de las alteraciones pulmonares y el compromiso óseo descritos previamente.